Informe de TC de tórax
Hallazgos: Árbol traqueo-bronquial principal permeable. Opacidades en vidrio esmerilado de significativa menor extensión que en estudio previo, actualmente en regiones declives de ambos lóbulos inferiores y del lóbulo superior derecho, se asocia a la leve engrosamiento septal liso, de menor cuantía que en estudio previo. No han aparecido focos de condensación. Derrame pleural bilateral de similar cuantía que en estudio previo, con pequeños lóculos en regiones no dependientes a derecha. Mínimo derrame pericárdico, sin cambios. Corazón de tamaño normal. Calcificaciones coronarias y en el plano valvular aórtico. Grandes vasos mediastínicos de trayecto habitual. El tronco de la arteria pulmonar mide 34 mm de diámetro. Ateromatosis calcificada de vasos supraaórticos y aorta. No se observan linfonodos mediastínicos aumentados de tamaño. Esqueleto torácico sin lesiones de aspecto agresivo.
Impresión: Derrame pleural bilateral, de similar cuantía, con signos que sugieren loculación a derecha. Signos de congestión pulmonar, de menor cuantía que en estudio previo. Dilatación del tronco arteria pulmonar, sin cambios significativos. Mínimo derrame pericárdico. Ateromatosis aortocoronaria y de vasos supraaórticos.